TC de tórax

Descripción de hallazgos:
Árbol tráqueo bronquial principal permeable. No se observan imágenes de condensación. Superficies pleurales y pericardio sin alteraciones. Persiste un pequeño nódulo de 4 mm. en el segmento posterior del lóbulo superior derecho (imagen 52). Ha aparecido un nódulo sólido de 5 mm. en el segmento anterior del lóbulo superior derecho (imagen 49) y un pequeño nódulo de 3 mm. en el segmento medial del lóbulo medio (imagen 76) Pequeño nódulo de 2 mm. en el mismo segmento ya visto en examen previo, sin cambios. Superficie pleural y pericardio sin alteraciones. Corazón de tamaño normal. Vasos mediastínicos de calibre y trayecto conservado. Catéter de reservorio subcutáneo pectoral derecho con su extremo distal en aurícula derecha. No se observa linfonodos mediastínicos aumentados de tamaño. Rasgo de fractura antiguo en el tercer arco costal lateral izquierdo. No se observan otras lesiones traumáticas o destructivas óseas. Algunas atelectasias subsegmentarias bibasales.

Impresión:
Persistencia de nódulo pulmonar en lóbulo superior derecho. Aparición de nódulo sólido del lóbulo superior derecho y lóbulo medio.